Informe de TC de tórax
Descripción de hallazgos: Conglomerado de adenopatías comprometiendo la región axilar derecha, miden hasta 3.5 cm., también hay adenopatías infra-claviculares de hasta 20 mm. En el mediastino se observa linfonodos de tamaño en límites normales. Aorta y arteria pulmonar de calibre normales. Pulmones expandidos, sin imágenes de consolidación, opacidades hipoventilatorias en las bases pulmonares. Pequeño nódulo pulmonar de 4 mm. en segmento anterior del lóbulo superior derecho.
Impresión: Pequeño nódulo pulmonar de aspecto indeterminado. Conglomerado de adenopatías en la región cervical derecha.